Tomografía computada de tórax

Hallazgos:
Examen técnicamente adecuado, buena opacificación arteria pulmonar y sus ramas No se observa defectos de llene en el árbol arterial pulmonar compatibles con trombos de tipo agudo ni crónico. El tronco arteria pulmonar de calibre normal, mide 28 mm de diámetro. Destaca aumento de calibre de las arterias lobares y segmentarias, con relación arteria - bronquio mayor a 1:1. Cociente arteria pulmonar/aorta menor de 1. Cámaras cardiacas de tamaño conservado. Calcificación en el anillo mitral. Tráquea y bronquios principales permeables. Resolución de las opacidades focales en vidrio esmerilado del lóbulo superior derecho. No han aparecido focos de condensación ni nódulos de carácter sospechoso. Resolución del derrame pleural bilateral. Patrón de atenuación en mosaico pulmonar bilateral, con menor calibre de las estructuras vasculares en las áreas hipodensas. Aorta de calibre conservado. Ateromatosis cálcica en la aorta y en arterias coronarias. Vía venosa yugular derecha con extremo distal en vena cava superior, aumento de densidad de las partes blandas adyacentes a la vena yugular interna en relación al sitio de ingreso del catéter, que determina leve compresión de la confluencia yugulo subclavia. No se visualiza de derrame pericárdico. Linfonodos mediastínicos sin caracteres de adenopatía por criterios de tamaño. Cambios degenerativos multisegmentarios. En lesiones óseas de aspecto agresivo. Algunos signos de daño hepático crónico.

Impresión diagnóstica:
Examen sin evidencias de tromboembolismo pulmonar. Dilatación de arterias pulmonares segmentarias y mosaico de perfusión pulmonar bilateral, hallazgos que podrían estar en contexto de hipertensión pulmonar. Resolución de los focos en vidrio esmerilado del lóbulo superior derecho y del derrame pleural. Aterosclerosis aórtica y coronaria. Cambios inflamatorios de partes blandas cervicales inferiores derechas en relación a sitio de acceso de catéter.